Tomografía computada de tórax
Descripción de hallazgos: Vía aérea principal permeable, traqueostomía bien situada, secreciones abundantes en la tráquea proximal a la traqueostomía. Atelectasia completa de los segmentos basales del lóbulo inferior izquierdo y parcial de los del lóbulo inferior derecho, sin cambios. No se observa condensaciones. Ascenso la cúpula frénica derecha. Derrame pleural laminar derecho e izquierdo leve, también sin variaciones. No se observa neumotórax. Grandes vasos mediastínicos permeables y de calibre conservado. Catéteres centrales periféricos bilaterales, con extremos en vena cava superior. Sonda enteral avanzada a abdomen. Corazón de tamaño normal, no se observa derrame pericárdico. No se identificaron adenopatías ni lesiones óseas destructivas. Tiroides aumentada de tamaño, con un nódulo hipodenso en el lóbulo izquierdo.